ANTECEDENTES CLÍNICOS:
Aneurisma de aorta abdominal.

HALLAZGOS:
Aorta torácica de trayecto y calibre conservado. Placas de ateroma parietales en el cayado y aorta descendente. La aorta ascendente mide 39 mm, el cayado aórtico 34 mm y la aorta descendente proximal 31 mm. Troncos supraaórticos permeables y de calibre conservado. Corazón de tamaño normal. Arteria pulmonar de calibre normal. Estenosis de vena cava superior distal. Circulación venosa colateral por la pared torácica y el mediastino a la VCI. No se observan adenopatías hiliares o mediastínicas. Extenso enfisema pulmonar, mayor de las regiones superiores. No se observan focos de condensación o nódulos sospechosos. Estructura ósea sin lesiones infiltrativas. Fractura por aplastamiento de T6, T8 y T12.

IMPRESIÓN:
Sin evidencia de aneurisma de aorta torácica. Aterosclerosis aórtica. Enfisema pulmonar. Estenosis de vena cava superior.